TC de tórax

Hallazgos:
Tráquea y bronquios principales permeables. Pulmones adecuadamente insuflados. No se identifican focos de condensación ni nódulos pulmonares mayores de 5 mm. Pleura y pericardio sin alteraciones. Corazón y cámaras cardiacas de tamaño normal. Aorta y grandes vasos mediastínicos de calibre normal. Como variante anatómica se observa emergencia común, de el tronco braquecefálico derecho y la carótida común izquierda. No se identifican adenopatías mediastínicas mayores de 10 mm. Pequeña hernia diafragmática posterior izquierda con contenido adiposo. Esqueleto óseo torácico sin evidencias de lesiones traumáticas ni destructivas.

Impresión:
Examen sin evidencias de diseminación intra torácica.